Tomografía computada de tórax

Hallazgos:
Cambios postquirúrgicos de reemplazo valvular aórtica, con prótesis mecánica, que muestra adecuado ángulo de apertura. En relación al seno no coronario se observa una dudosa imagen de defecto para valvular pequeño, de aproximadamente 1,5 mm. No se observan seudoaneurisma ni colección paravalvulares. Dilatación de la aorta ascendente hasta el origen de los vasos supraaórticos. Restantes segmentos de la aorta torácica son de calibre normal. Placas ateromatosas parcialmente calcificadas aórticas, con leve cantidad en aorta ascendente y porción sinusal. Troncos supraaórticos de origen habitual y elongados, con placas ateromatosas calcificadas en origen de ambas arterias subclavias. Las medidas de la raíz y de la aorta son: Anillo metálico: 26 mm diámetro externo, 21 mm de diámetro interno. Porción sinusal máximo: 50,2mm. Unión sino tubular. 43,3 mm. Aorta ascendente proximal. 43,8 mm. Aorta ascendente distal: 42 mm. Arco aórtico: 33 mm. Istmo de la aorta: 29 mm. Aorta torácica descendente: 24 mm. Origen de ambas arterias coronarias permeables, sin placas estenóticas en sus tercios proximales evaluables. Algunas calcificaciones en vasos coronarios. Tronco la arteria pulmonar de calibre normal. Aumento de tamaño y engrosamiento del VI. El VI presenta un diámetro diastólico en cuatro cámaras de 58 mm aproximadamente. La pared del septo ventricular en su tercio basal alcanza un grosor de hasta 19 mm. La pared lateral mide 11 mm. El VI presenta un volumen de fin de diástole de 123 ml/m² y una fracción de eyección de 41%. Pericardio sin derrame. La pared del VD contacta el borde posterior del esternón. No se observan adenopatías mediastínicas ni axilares. Vía aérea central principal permeable. Parénquima pulmonar visible sin alteraciones significativas. Suturas de esternotomía en línea media, continuas. En segmentos visualizados del abdomen se identifican algunas lesiones hipodensas hepáticas, con densidad cercana al agua, que pueden corresponder a quistes.

Impresión:
Cambios postquirúrgicos de reemplazo valvular aórtico con prótesis mecánica. Dudosa imagen de un pequeño defecto para valvular. Dilatación de la raíz y de aorta ascendente. Ateromatosis aortocoronaria y de vasos supraaórticos. No se demostró lesiones obstructivas de los vasos coronarios. Moderada dilatación y leve disfunción sistólica del VI, que muestra hipertrofia excéntrica.